TC de tórax
Descripción de hallazgos: El examen demuestra una importante elevación del hemidiafragma izquierdo que determina ubicación más elevada de lo habitual del estómago y el ángulo esplénico del colon, la interfase correspondiente al hemiadiafragma impresiona continua, existiendo un importante adelgazamiento de la cúpula frénica izquierda, sugerente de una eventración. No observo evidencias de hernia diafragmática. El hemidiafragma derecho no muestra alteraciones. Tráquea y bronquios principales permeables. Nódulo pulmonar de 5 mm subpleural triangular en el lóbulo medio, sugerente de un linfonodo. No hay derrame pleural ni pericardio. Corazón y estructuras del mediastino desplazadas hacia la derecha, notese calcificaciones ateromatosas en el arco aórtico y en menor medida la aorta descendente.
Impresión: Hallazgos sugerentes de una eventración que compromete hemidiafragma izquierdo con importante elevación secundaria y fenómenos atelectásicos en la base pulmonar correspondiente.